Tomografía computada de tórax
Hallazgos: Árbol tráqueo-bronquial principal permeable. Grandes vasos mediastínicos de trayecto y calibre normal. Corazón de tamaño normal. No se observa linfonodos mediastínicos aumentados de tamaño. Pulmones bien insuflados. En el segmento apicoposterior del lobulo superior izquierdo se observan opacidades lineales y leve dilatación bronquial de aspecto cicatricial. Inferior a esta zona se observa un nódulo de 10 mm de diámetro mayor. No se observa derrame pleural.
Impresión: Nódulo pulmonar izquierdo de aspecto tomográfico indeterminado. Se sugiere control en 6 meses